Descripción de hallazgos: Leve ascenso del hemidiafragma derecho. Vía aérea central principal permeable, con secreciones en bronquio fuente derecho e imágenes de impactación mucosa asociado a mayor engrosamiento bronquial de los segmentos basales del lóbulo inferior. Foco de condensación basal posterior derecho y algunas opacidades en vidrio esmerilado y de relleno alveolar en segmentos medial. Leve a moderado enfisema centroacinar bilateral no confluente y mínimo paraseptal, que predomina en lóbulo superiores. Bullas enfisematosas subpleurales en el segmento medial del lóbulo medio de hasta 47 mm. Nódulo sub pleural calcificado en lóbulo inferior izquierdo y otro más pequeño adosado a la cisura izquierda con aspecto de linfonodo intrapulmonar. No se identifican otros nódulos pulmonares mayores de 3 mm. Corazón de tamaño normal. Calcificaciones en vasos coronarios. Pericardio fino, sin derrame. Grandes vasos mediastínicos de calibre y trayecto conservado. Tronco de la arteria pulmonar de 28 mm. Calcificaciones parietales aórticas y de troncos supraaórticos. No identifico linfonodos mediastínicos mayores de 10 mm. Esqueleto torácico sin lesiones agresivas evidentes. Nódulo suprarrenal izquierdo de 20 mm, con densidad grasa (-80 UH), sugerente de un mielolipoma.
Impresión: Foco de condensación de aspecto inflamatorio infeccioso en el lóbulo inferior derecho. Eventualmente considerar controlar de acuerdo evolución. Enfisema pulmonar leve-moderado. Ateromatosis aortocoronaria y de vasos supraaórticos. Nódulo suprarrenal izquierdo con densidad grasa, sugerente de mielolipoma.